HALLAZGOS:
Se logra adecuada opacificación de la arteria pulmonar, la que es de calibre normal a nivel de su tronco principal. No se identifica defectos de llene sugerentes de trombos. Árbol tráqueo-bronquial principal permeable. Grandes vasos mediastínicos de trayecto y calibre normal. Pulmones regularmente insuflados. Bandas atelectásicas bibasales bilaterales. Se observa escaso derrame pleural bilateral, asociado a atelectasias bibasales y en lóbulo medio y bronquiectasias. No hay evidencia de derrame pleural ni neumotórax. Linfonodos mediastínicos de tamaño dentro de límites normales. Aumento del número de linfonodos axilares a derecha, inespecíficos. Corazón de tamaño normal, sin signos de sobrecarga ventricular derecha ni derrame pericárdico.

IMPRESIÓN:
Examen negativo para tromboembolismo pulmonar. Los hallazgos descritos pueden estar en un contexto inflamatorio-infeccioso en resolución. PREINFORME - PENDIENTE VALIDAR